HALLAZGOS:
Árbol traqueo-bronquial principal permeable. En el segmento posterior del lóbulo superior derecho se observa una opacidad mal definida asociada a calcificaciones y bronquiectasias por tracción, de aspecto cicatricial. Focos de condensación apicales bilaterales y otro pequeños focos periféricos en el tercio superior de ambos pulmones, asociado a dilatación bronquial. No se observan nódulos pulmonares mayores a 4 mm. Superficies pleurales y pericardio sin alteraciones. Corazón de tamaño normal. Grandes vasos mediastínicos de calibre y trayecto normales. Calcificaciones parietales aórticas. No se observan linfonodos hiliares ni mediastínicos mayores a 10 mm. Esqueleto torácico sin lesiones infiltrativas. Pectus excavatum.

IMPRESIÓN:
Examen sin evidencias de diseminación torácica de primario conocido. Cicatriz parenquimatosa en el lóbulo superior derecho. La opacidades periféricas superiores y biapicales pueden estar en contexto de una fibroelastosis pleuropulmonar.